Hallazgos: Fenómenos hipoventilatorios en el aspecto dorsal de ambos campos pulmonares. No se identifican imágenes de condensación en el parénquima pulmonar. No se identifican signos de neumotórax ni derrame pleural. Árbol traqueo bronquial principal, permeable, sin lesiones. Esófago torácico de características habituales. No se identifican linfonodos mediastínicos aumentados de tamaño. Cámaras cardíacas de tamaño normal. No se observa derrame pericárdico. Aorta de calibre normal. Las estructuras vasculares mediastínicas sin alteraciones. No se observa rasgos de fractura.
Impresión: Examen sin hallazgos significativos.